TC DE TÓRAX

DESCRIPCIÓN DE HALLAZGOS:
Examen técnicamente adecuado, con buena opacificación de la arteria pulmonar y sus ramas. No se observan defectos de llene en el árbol arterial pulmonar compatibles con trombos. Tronco de la arteria pulmonar de 28 mm de diámetro. Cámaras cardiacas de tamaño conservado, con relación VD/VI < 1. Ateromatosis cálcica de arterias coronarias. Resto de grandes vasos mediastínicos de calibre y trayecto normales. Ateromatosis cálcica de aorta y troncos supra-aorticos. Adenopatías mediastínicas bilaterales a nivel paratraqueal inferior, subcarinales, prevascualres, para-aorticas y peri esofágicas de hasta 10 mm. Adenopatías hiliares derechas. Leve derrame pleural bilateral. Pericardio sin alteraciones. Árbol traqueo-bronquial principal permeable. Atelectasias subsegmentarias en el lóbulo medio y língula. No se observan focos de condensación. Patrón de atenuación en mosaico bilateral asociado a engrosamiento septal liso y opacidades centrolobulillares periféricas de predominio en lóbulo medio y ambos lobulos inferiores, posiblemente en contexto congestivo. Nódulos pulmonares sub-sólidos en el segmento anterior del LSD de 7 mm (img 101) y de 6 mm ( img 104). Se identifican otros dos nódulos de 6 mm en el segmento anterior del LSI (img 135). Esqueleto torácico sin lesiones traumáticas ni infiltrativas evidentes.

IMPRESIÓN:
Examen sin evidencias de tromboembolismo pulmonar. Engrosamiento septal liso y patrón de atenuación en mosaico asociado a opacidades centrolobulillares bilaterales que impresionan estar en contexto de congestion. Nódulos pulmonares bilaterales de naturaleza indeterminada. Adenopatias mediastinicas e hiliares a derecha. Ateromatosis cálcica aorto-coronaria.